Hallazgos: Nódulo sólido de 5 mm de diámetro en el segmento anterior de lóbulo superior derecho, sin cambios significativos. Tráquea y bronquios principales permeables. Estructuras vasculares mediastínicas de trayecto y calibre normales. Escasas placas calcificadas en el arco aórtico No se observa linfonodos mediastínicos aumentada de tamaño. Corazón de tamaño normal. Pericardio fino. No se observan nódulos pulmonares. No se observa derrame pleural.
Impresión: Pequeño nódulo pulmonar del LSD sin cambios significativos